TC DE TÓRAX
HALLAZGOS: Árbol traqueo-bronquial principal permeable. Múltiples áreas de atenuación en vidrio esmerilado, de distribución periférica y peribroncovascular, bilaterales, difusa, algunas de ellas condensantes hacia las bases. Superficies pleurales y pericardio sin alteraciones. Corazón de tamaño normal. Dilatación del tronco de la arteria pulmonar, mide hasta 34 mm de diámetro transverso. Aorta torácica de trayecto y calibre normales. Adenopatía paratraqueal derecha de 12 mm de diámetro. Disminución de altura del cuerpo vertebral de T7, asociado a platillos articulares irregulares.
IMPRESIÓN: Hallazgos imagenológicos inespecíficos, considerar neumonía por COVID 19 entre diagnósticos diferenciales. Correlacionar clinicamente. Dilatación del tronco de la arteria pulmonar. Discreta aplanamiento de cuerpo vertebral de T7.